Informe de TC de tórax
Hallazgos: Árbol traqueobronquial principal permeable. Pulmones regularmente insuflados, atelectasia subsegmentaria de la língula. No se demostró adenopatías hiliares ni mediastínicas. Silueta cardíaca de tamaño normal, grandes vasos del mediastino de calibre y trayecto conservados. Nódulo ovalado perivascular de 5 mm en lóbulo inferior izquierdo (imagen 160). Superficies pleurales, pericardio sin alteraciones.
Impresión diagnóstica: Pequeño nódulo pulmonar con características de posible linfonodo.